Tomografía computada de tórax

Hallazgos:
Árbol tráqueo-bronquial permeable. Pulmones adecuadamente insuflados, se observa aumento de atenuación en segmentos basales de ambos lóbulos inferiores sugerente de colapso alveolar por decúbito. Sin imágenes de condensación ni nódulos. Superficies pleurales y pericardio sin alteraciones. Corazón de tamaño normal. Grandes vasos mediastínicos de trayecto y calibre normales. No se observan linfonodos mediastínicos aumentados de tamaño. Tiroides de aspecto normal. Esqueleto torácico sin lesiones traumáticas ni infiltrativas evidentes.

Impresión:
Examen sin hallazgos patológicos.